Hallazgos:
Artefactos de movimiento que limitan parcialmente la evaluación. Tráquea y bronquios permeables. Ascenso moderado del aspecto posterior del hemidiafragma derecho. Atelectasia en el lóbulo inferior derecho y condensación secundaria. Leve derrame pleural derecho sin signos de tabicación. Foco de aumento atenuación en vidrio esmerilado en la región apical del lóbulo superior izquierdo. Leve enfisema pulmonar de predominio paraseptal. Vía venosa con extremo en vena cava superior. Aorta torácica y arteria pulmonar de calibre conservado. Corazón de tamaño normal. No se observan adenopatías hiliares o mediastínicas. Cuerpo extraño en la base pulmonar derecha (proyectil). Estructura ósea sin lesiones destructivas o infiltrativas.

Impresión:
Ascenso del hemidiafragma derecho. Leve derrame pleural derecho y atelectasia en el lóbulo inferior. Foco de aumento atenuación en vidrio esmerilado superior izquierda que puede ser de origen inflamatorio. Leve enfisema pulmonar.